Informe de TC de tórax

Hallazgos:
Examen técnicamente adecuado, con buena opacificación de la arteria pulmonar y sus ramas. No se observan defectos de llene en el árbol arterial pulmonar compatibles con trombos. Tronco de la arteria pulmonar de 33 mm de diámetro. Corazón aumentado de tamaño. Cámaras cardiacas de tamaño conservado, con relación VD/VI < 1. Grandes vasos mediastínicos sin alteraciones. Ateromatosis calcificada aórtico-coronario. No se observan linfonodos mediastínicos aumentados de tamaño. Leve derrame pleural derecho y laminar izquierdo. Pericardio sin alteraciones. Árbol traqueo-bronquial principal permeable. Pulmones con opacidades parcheadas en vidrio esmerilado, bilaterales predominando lóbulos superiores, peribroncovasculares y subpleurales. No se identifican nódulos pulmonares mayores de 5 mm de diámetro. Esqueleto torácico sin lesiones traumáticas ni destructivas

Impresión diagnóstica:
Examen sin evidencias de tromboembolismo pulmonar. Neumonía multifocal con patrón indeterminado para neumopatía por Covid-19. Ateromatosis aórtica y coronaria. Dilatación del tronco de la arteria pulmonar que puede ser secundario a hipertensión pulmonar. Cardiomegalia.